Hallazgos: Examen limitado por artefacto de movimiento respiratorio. Vía aérea principal permeable. No se observa focos de condensación ni nódulos de carácter sospechoso. Pequeño quiste aéreo de pared fina en el lóbulo inferior derecho, inespecífico. No se observa derrame pleural. Aumento difuso de tamaño de la glándula tiroides. Grandes vasos mediastínicos permeables y de calibre conservado. Corazón de tamaño normal. Calcificaciones en arterias coronarias. No se observaron adenopatías. Várices periesofágicas. Fracturas costales anteriores derechas no desplazadas.
Impresión: Ateromatosis coronaria. Bocio difuso. Várices periesofágicas. Fracturas costales anteriores derechas.